DESCRIPCIÓN DE HALLAZGOS: Árbol traqueo-bronquial principal permeable. No se observa imágenes de condensación ni nódulos sospechosos. Derrame pleural laminar bilateral y atelectasias subsegmentarias en los segmentos basales posteriores. Pericardio sin alteraciones. Corazón de tamaño normal. Grandes vasos mediastínicos de trayecto y calibre habituales. No se observan linfonodos mediastínicos aumentados de tamaño. Fracturas de aspecto avulsiva de la apófisis espinosa de T4, T5 y T6. Fractura escapular izquierda no desplazada.
IMPRESIÓN DIAGNÓSTICA: Derrame pleural laminar bilateral asociado atelectasias subsegmentarias pasivas. Fracturas de aspecto avulsivo de las apofisis espinosa de T4 a T6. Fractura escapular izquierda no desplazada.